TC de tórax
Descripción de hallazgos: Árbol tráqueo-bronquial principales permeable, con discreto engrosamiento difuso de las paredes bronquiales e impactaciones mucosas periféricas. Pulmones sin imágenes de condensación ni nódulos. Algunas tenues opacidades nodulares en vidrio esmerilado periféricas mal definidas en los lóbulos superiores. Enfisema paraseptal y centrolobulillar sin variaciones. Superficies pleurales y pericardio sin alteraciones. Corazón de tamaño normal. Grandes vasos mediastínicos de calibre y trayecto normales. Ateromatosis parcialmente calcificada aórtica, coronaria y de troncos supra aórticos. No se observa linfonodos mediastínicos ni hiliares aumentados de tamaño. Esqueleto torácico sin lesiones infiltrativas evidentes. Secuelas traumáticas costales derechas. Reservorio de quimioterapia pectoral derecho, con catéter con extremo distal en vena cava superior.
Impresión diagnóstica: Examen sin evidencias de diseminación torácica. Enfisema pulmonar. Ateromatosis aortocoronaria.